TOMOGRAFÍA COMPUTADA DE TÓRAX
DESCRIPCIÓN DE HALLAZGOS: Árbol traqueo-bronquial principal permeable. Pulmones adecuadamente insuflados, sin imágenes de condensación. Persiste el aumento atenuación en vidrio esmerilado y leve retículo en el lóbulo inferior y medio. La opacidad paravertebral derecha ha disminuido de densidad, actualmente se observa una pequeña área de aumento atenuación en vidrio esmerilado y bandas parenquimatosa, de aspecto residual. Persiste nódulo subpleural de 5 mm ubicado en el segmento lateral del lóbulo inferior izquierdo (imagen 102), sin cambios. Superficies pleurales y pericardio sin alteraciones. Corazón de tamaño normal. Leve ateromatosis aortica. Grandes vasos mediastínicos de trayecto y calibre normales. No se observan linfonodos mediastínicos aumentados de tamaño. Esqueleto torácico sin lesiones traumáticas ni infiltrativas evidentes. Clips quirúrgicos en lecho vesicular.
IMPRESIÓN: Regresión parcial de la opacidad paravertebral del LID, con cambios de aspecto residual en este control. Pequeño nódulo del lóbulo inferior izquierdo, de aspecto indeterminado, sin cambios respecto a estudio previo.